TC de tórax

Hallazgos:
Árbol traqueobronquial permeable. Pulmones adecuadamente sus lados, sin imágenes de condensación ni nódulos pulmonares sospechosos. Trazas de enfisema, bulla de 15 mm en lóbulo superior izquierdo. Tenues opacidades centrolobulillares apicales Bandas atelectásicas en segmento inferior de la língula. Grandes vasos mediastínicos de calibre conservado. Como variante anatómica se observa emergencia de carótida común izquierda desde el tronco braquiocefálico derecho. Corazón de tamaño conservado. Ateromatosis del arco aórtico. Superficie pleural y pericardio sin alteraciones. No se observan linfonodos mediastínicos aumentados de tamaño. Esqueleto torácico sin lesiones destructivas. Espondilosis dorsal.

Impresión:
Sin evidencia de diseminación torácica. Mínimo enfisema, signos de bronquiolitis respiratoria.